Hallazgos:
Árbol traqueo-bronquial principal permeable. Opacidades pulmonares bilaterales en vidrio esmerilado con predominio en las bases pulmonares, donde presenta una distribución periférica, en los lóbulos superiores es más bien peribroncovascular, se asocia a retículo periférico, algunos quistes pulmonares y bronquioloectasias por tracción, especialmente en el tercio medio. Pequeño foco de panal en el segmento anterior del lóbulo superior izquierdo. Áreas de enfisema paraseptal y centrolobulillar leve a moderado en lóbulos superiores con predominio a izquierda. No se observa focos de condensación ni nódulos de carácter sospechoso. Superficies pleurales y pericárdica normales. Arteria pulmonar de 35 mm de diámetro, resto de los grandes vasos mediastínicos de calibre y trayecto normales. Ateromatosis aórtica. No se observa adenopatías. Corazón de tamaño normal. Extensas calcificaciones en arterias coronarias. Espondilosis dorsal, fracturas costales antiguas 4ta y 5ta costilla izquierdas

Impresión diagnóstica:
Enfermedad pulmonar difusa fibrosante con patrón inconsistente con UIP. Entre los diagnósticos diferenciales considerar NSIP fibrótica y colagenopatía. Enfisema pulmonar. Dilatación de la arteria pulmonar que puede estar representando hipertensión pulmonar. Ateromatosis aortico-coronario.